TC de tórax

Hallazgos:
Reservorio quimioterapia en región pectoral derecha, con extremo distal en vena cava superior. Árbol traqueobronquial principal permeable. No se observan imágenes de condensación. Nódulo de 3 mm en el segmento superior del lóbulo inferior izquierdo (imagen 156) y de 5 mm en el segmento basal posterior del lóbulo inferior izquierdo (imagen 186), sin cambios respecto a estudio previo. Leve enfisema paraseptal en ápices pulmonares y trazas de enfisema centroacinar. Superficies pleurales y pericardio sin alteraciones. Corazón de tamaño normal. Calcificaciones en vasos coronarios. Grandes vasos mediastínicos de calibre y trayecto normales. Tenues calcificaciones en el arco aórtico. No se observan linfonodos mediastínicos aumentados de tamaño. Linfonodo calcificado paracardíaco izquierdo, sin cambios. Trombosis de aspecto crónico de la vena yugular interna derecha asociado a estenosis de la vena cava superior, similar al estudio previo. Cambios degenerativos de la columna dorsal.

Impresión diagnóstica:
Nódulos pulmonares izquierdos sin cambios. Resto del estudio sin nuevos hallazgos..